Informe de TC de tórax
Hallazgos: Válvula aortica tipo 0, con velos engrosados y calcificados, con buena movilidad, presentan leve prolapso hacia el VI. Tronco arterial braquiocefálico y arteria carótica común izquierda de trayecto y calibre normal. No se identifica el segmento proximal de la arteria subclavia izquierda, hacia distal se encuentra permeable por vasos provenientes de la región cervical. Coartación aórtica a nivel del istmo, mide aproximadamente 14 x 11 mm de diámetro, con dilatación postestenótica de hasta 31 x 35 mm. Se identifica un bypass entre la aorta ascendente distal y la aorta descendente proximal, que transcurre por el lado izquierdo del arco aórtico, sobre el tronco de la arteria pulmonar, permeable y de calibre homogéneo, mide 15 x 17 mm. Presenta algunas calcificaciones parietales distales. Medidas de la aorta: Segmento Medida (mm) Anillo valvular aórtico 23 x 23 Porción sinusal 30 Unión sino-tubular 24 Aorta ascendente proximal 27 x 29 Aorta ascendente distal 24 x 25 Arco aórtico transverso 20 x 17 Arco aórtico distal 15 x 17 Istmo 14 x 11 Aorta descendente 28 x 30 Aorta infradiafragmática 21 x 22 Aorta a la altura del tronco celíaco 19 x 21 Aorta a la altura de la arteria mesentérica superior 18 x 20 Aorta a la altura de las arterias renales 16 x 18 Aorta infrarrenal 13 x 15 Tronco de la arteria pulmonar de 22 mm de diámetro. Corazón de tamaño conservado. Hipertrofia simétrica del ventrículo izquierdo. Linfonodos mediastínicos de tamaño normal. Superficies pleurales y pericardio sin alteraciones. Árbol traqueo-bronquial principal permeable. Disminución de volumen del lóbulo superior izquierdo. Pulmones sin imágenes de condensación ni nódulos sospechosos. Secuelas de fracturas en arcos costales posteriores de las costillas 4° a 7° izquierdas. Atrofia muscular de la pared torácica izquierda.
Impresión: Coartación de la aorta tratada con bypass entre aorta ascendente y aorta descendente, permeable, sin signos de estenosis. Hipertrofia del ventrículo izquierdo.